Informe de TC de tórax
Hallazgos: Examen técnicamente adecuado con buena opacificación de la arteria pulmonar y sus ramas. No se observa defectos de llene del árbol arterial pulmonar compatible con trombos. Tronco de la arteria pulmonar de 23 mm de diámetro. Cámaras cardíacas de tamaño conservado, con relación VD/VI menor a 1. Restantes vasos mediastínicos de trayecto y calibre normales. Calcificaciones parietales aórticas. Adenopatías paratraqueales inferiores derechas, paraaórticas, retrocrurales y conglomerado adenopático periesofágico de 20 x 28 mm. Adenopatía cervical inferior izquierda de 17 mm. Corazón de tamaño normal. No se observa derrame pericárdico. Árbol tráqueo bronquial principal permeable. Opacidad nodular alveolar mal delimitada con broncograma aéreo de 9 mm en el segmento superior del lóbulo inferior derecho (imagen 84). No se observa derrame pleural ni neumotórax. No se observa lesiones óseas traumáticas ni destructivas en el esqueleto torárico. Nódulos hipodensos tiroideos de hasta 11 mm a izquierda.
Impresión: Adenopatías mediastínicas y cervical inferior izquierda, en el contexto de enfermedad de base. Opacidad nodular del lóbulo inferior derecho de naturaleza indeterminada. Ateromatosis aórtica.